TOMOGRAFÍA COMPUTADA DE TÓRAX
DESCRIPCIÓN DE HALLAZGOS: Traquea y bronquios permeables, de calibre normal. Parénquima pulmonar sin focos de condensación ni nódulos mayores de 3 mm. Bronquiectasia aislada en el lóbulo inferior derecho. Opacidades hipoventilatorias basales bilaterales. Grandes vasos de trayecto y calibre normal. Corazón de tamaño normal. Engrosamiento de la válvula aórtica. Pericardio sin alteraciones. Linfonodos hiliares y mediastínicos normales. Aumento de tamaño de la glándula tiroides. Ascitis.
IMPRESIÓN: Examen sin hallazgos sugerentes de neumonia. Bocio.